TC DE TÓRAX

DESCRIPCIÓN DE HALLAZGOS:
Se obtuvo buena opacificación del territorio arterial pulmonar mediante la inyección de contraste yodado endovenoso. Hubo moderado a severo artefacto de movimiento respiratorio, que limita la valoración, especialmente en los lóbulos inferiores. El tronco de la arteria pulmonar mide 2.9 cm, se observa adecuada permeabilidad hasta el nivel segmentario, no encontrando imágenes sugerentes de trombo. La relación de diámetro entre ventrículo derecho y ventrículo izquierdo es menor a 1. Corazón de tamaño normal. Dilatación leve de la aorta ascendente, que alcanza 4.2 cm. Ateromatosis del arco aórtico, destacando una placa mixta de superficie irregular. Placas ateromatosas parcialmente calcificadas en aorta descendente. No observo derrame pleural. En parénquima pulmonar se ve atelectasia pasiva de segmentos basales posteriores de ambos lóbulos inferiores. Hay un compromiso difuso del esqueleto torácico, caracterizado fundamentalmente por pequeñas lesiones líticas, asociado a múltiples fracturas costales de la mayoría de los arcos costales anteriores a ambos lados, hay una fractura del tercio medio del segundo arco costal izquierdo, que presenta importante componente de partes blandas asociado. No se observa contenido hiperdenso en el territorio arterial pulmonar.

IMPRESIÓN:
Sin evidencias de tromboembolismo pulmonar actual. Compromiso difuso del esqueleto torácico asociado a numerosas fracturas costales bilaterales, plantean como posibilidad diagnóstica un mieloma. Ateromatosis significativa del arco aórtico. Dilatación de la aorta ascendente.